TC de tórax

Hallazgos:
Árbol traqueo-bronquial principal permeable. Ascenso del hemidiafragma izquierdo. Atelectasia pasiva en el lóbulo inferior izquierdo. No se observan imágenes de condensación. Pequeños nódulo calcificado, benigno. No se observan nódulos sospechosos. Finas bandas atelectásicas bibasales. Corazón de tamaño normal. Pericardio sin alteraciones. No se observa derrame pleural. Grandes vasos mediastínicos de trayecto y calibre normales. No se observan adenopatías mediastínicas ni axilares. Linfonodo de 7 mm en región pectoral izquierda. Esqueleto torácico sin lesiones traumáticas ni infiltrativas evidentes. Lesión esclerótica en cuerpo vertebral de T12 (1090 UH), compatible con un foco de enostosis. HALLAZGOS: Examen sin evidencia de diseminación torácica. Linfonodo en región pectoral izquierda, inespecífico.